Informe de TC de tórax
Hallazgos: Vía aérea permeable. No se observa áreas de condensación. Pequeños nódulos pulmonares derechos calcificados, benignos. No se observa nódulos mayores de 4 mm. No se observa derrame pleural ni neumotórax. Engrosamiento pleuroapical bilateral. No se observa linfonodos mediastínicos aumentados de tamaño. Corazón de tamaño normal. Grandes vasos mediastínicos de calibre y trayecto normales. Placas de ateroma parcialmente calcificadas parietales aórticas. Nódulo heterogéneo en lóbulo tiroideo derecho, de 20 mm. Focos de esclerosis poco delimitados en cuerpos vertebrales T4 y T5.
Impresión: Nódulo tiroideo derecho. Focos escleróticos vertebrales dorsales, inespecíficos. Ateromatosis aórtica.